TC de tórax

Descripción de hallazgos:
Han aparecido numerosos nódulos pulmonares bilaterales y la mayoría de los preexistentes han aumentado de tamaño. El de mayor tamaño se ubica en el lóbulo inferior derecho segmento lateral y mide aproximadamente 12 mm de diámetro. Han aparecido adenopatías hiliares a derecha la mayor de ellas de 15 mm de diámetro. Placa metálica vertebral anterior a nivel de D1. El árbol traqueobronquial principal permeables. Estructuras vasculares mediastínicas sin alteraciones. Adenopatías mediastínicas paratraqueales derechas confluentes, con pérdida de la definición de sus contornos. Cámaras cardiacas de tamaño normal. No se observa derrame pleural.

Impresión:
Aumento de tamaño y número de las lesiones pulmonares compatibles con metástasis. Adenopatías mediastínicas e hiliares a derecha.